Descripción de hallazgos: Árbol traqueo-bronquial principal permeable. Pulmones adecuadamente insuflados, sin imágenes de condensación. Se observa enfisema centrolobulillar y paraseptal bilateral de predominio en los lóbulos superiores y en los segmentos superiores de los lóbulos inferiores. Se observa nódulo sólido de 5 mm en el segmento anterior del LID y otro nódulo sólido subpleural de 4 mm en el segmento superior del LII. Hay otros múltiples nódulos calcificados bilaterales y algunas opacidades nodulares. Superficies pleurales y pericardio sin alteraciones. Corazón de tamaño normal. La aorta ascendente mide hasta 41 mm. Ateromas calcificados aórticos y extensas calcificaciones en al válvula aórtica. Grandes vasos mediastínicos de trayecto normal. No se observan linfonodos mediastínicos aumentados de tamaño. Esqueleto torácico sin lesiones. Incidentalmente se aprecia aumento de la densidad hepática y una lesión redondeada de aspecto quística renal derecha.
Impresión diagnóstica: Enfisema centrolobulillar y paraseptal bilateral. Pequeños nódulos pulmonares sólidos de hasta 5 mm naturaleza indeterminada. Dilatación leve de la aorta ascendente. Valvulopatia aórtica.